Tomografía computada de tórax
Descripción de hallazgos: Aorta torácica permeable y de calibre normal en todos sus segmentos, sin alteraciones parietales significativas. En particular no identifico flaps de disección ni imágenes sugerentes de hematomas intramurales. Troncos supraaórticos de origen convencional, permeables y de calibre normal. Dos arterias bronquiales derechas, una que nace del arco mide menos de 2 mm y otra levemente dilatada surge desde la aorta descendente y mide 4 mm. Tronco de la arteria pulmonar y sus ramas principales se observan permeables y de calibre conservado. Corazón de tamaño normal. Pericardio fino, sin derrame. No se observa derrame pleural. Árbol traqueobronquial principal permeable. Secreciones en tráquea y bronquio fuente derecho. Focos de condensación en lóbulos superior e inferior derechos, de bordes irregulares, con broncograma aéreo y asociados a disminución de volumen y múltiples nódulos satélites y opacidades en vidrio esmerilado adyacentes. El foco de condensación del lóbulo superior derecho muestra una cavitación hacia la región apical, adyacente a la cual tras el uso de contraste se evidencia un pequeño foco hiperdenso de 7 mm, que en adquisición más tardía no varía significativamente. Otra condensación alargada, irregular y no cavitada, se ubica hacia el aspecto medial de los segmentos superior y basal medial del LID y muestra similares características. Opacidades en vidrio esmerilado en ambos lóbulos inferiores y nódulos centrolobulillares de configuración tipo árbol en brote en segmentos apico-posterior del LSI y en la língula, asociados a engrosamiento bronquial. Adenopatías paratraqueales inferiores e hiliares derechas y subcarinales de hasta 13 mm. Esqueleto torácico sin lesiones agresivas evidentes.
Impresión: Focos de condensación del pulmón derecho y nódulos centrolobulillares bilaterales de aspecto infeccioso inflamatorio. Considerar dentro del diagnóstico diferencial infección activa por tuberculosis. Foco de condensación superior derecho cavitado y con una pequeña imagen hiperdensa que aparece tras el uso de contraste, esto último puede traducir una dilatación vascular o un pequeño punto de sangrado. Arteria bronquial derecha dilatada. Adenopatías mediastínicas e hiliares de aspecto reactivo.